Informe de TC de tórax

Descripción de hallazgos:
En el territorio vascular pulmonar todos los vasos explorados presentan calibre normal, sin defectos de llene que sugieran tromboembolismo. El tronco de la arteria pulmonar mide 2.2 cm y la relación ventrículo derecho-ventrículo izquierdo es menor de 1. Corazón de tamaño conservado. No se observa linfonodos hiliares o mediastínicos aumentados de tamaño. Tráquea y bronquios principales permeables. No se observan focos de condensación. Bandas atelectásicas basales izquierdas. En el resto del parénquimas se observan algunas áreas de aumento de densidad en vidrio esmerilado que alternan con zonas de menor densidad, lo que puede corresponder a trastorno de ventilación del parénquima por cambios inflamatorios de la vía aérea distal. En el lóbulo medio se observa un pequeño nódulo de 4 mm.

Impresión diagnóstica:
Examen negativo para tromboembolismo pulmonar. Bandas atelectásicas basales izquierdas. Hallazgos sugerentes de cambios inflamatorios de la vía aérea distal. Pequeño nódulo en el lóbulo medio de aspecto tomográfico indeterminado.